Tomografía computada de tórax

Descripción de hallazgos:
Adecuada opacificación de la arteria pulmonar y sus ramas principales, no identificando defectos de llene en el árbol arterial pulmonar compatibles con tromboembolismo. Tronco de la arteria pulmonar de calibre normal, mide 22 mm. Corazón de tamaño normal, sin signos de sobrecarga ventricular derecha. Aorta torácica de calibre conservado, con leves calcificaciones en región sinusal y en arco. Troncos vasculares supraaórticos, permeables y de calibre normal, sin alteraciones parietales significativas. Pericardio fino, sin derrame. No se observa derrame pleural. Engrosamientos pleuroparenquimatosos biapicales cicatriciales asociados a bronquiolectasias. Trazas de enfisema centroacinar. No se observan focos de consolidación ni nódulos mayores de 5 mm. Adenopatías paratraqueales inferiores izquierdas, subcarinales e hiliares derechas de hasta 12 mm. Adenopatía axilar derecha de 13 mm. Árbol traqueobronquial principal permeable. Engrosamiento bronquial difuso Patrón de atenuación no homogénea del parénquima pulmonar, con menor densidad en lóbulo medio, língula y en algunas regiones de lóbulos inferiores izquierdo y en menor cuantía el LID. En el lóbulo medio y en la língula se observa disminución de calibre de estructuras vasculares pulmonares, donde además se aprecian algunas pequeñas bronquiectasias. Esqueleto torácico sin lesiones agresivas evidentes. Cambios degenerativos en columna dorsal y hemangioma en cuerpo vertebral dorsal bajo.

Impresión:
Estudio sin evidencia de tromboembolismo pulmonar. Ateromatosis aórtica y de vasos supraaórticos. Adenopatías mediastínicas, hiliares derechas y axilar derecha indeterminadas. Patrón de atenuación en mosaico, que pueden estar en contexto de compromiso de la vía aérea.